Informe de TC de tórax
Antecedentes clínicos: Neoplasia de próstata. Control. Se dispone de tomografía de agosto de 1017.
Hallazgos: Tráquea y bronquios permeables. No se observan focos de condensación ni nódulos mayores 3 mm. Superficies pleurales normales. Aorta torácica y arteria pulmonar de calibre conservado. Placas de ateroma en la pared aórtica. Úlcera aterosclerótica en el cayado aórtico. Arteria subclavia derecha aberrante como variante. Corazón de tamaño normal. Adenopatías en el mediastino periesofágica y retrocrurales, de hasta 13 mm de diámetro que no estaban presentes previamente. Linfonodos cervicales inferiores y axilares normales. En la estructura ósea destacan numerosas lesiones escleróticas en cuerpos vertebrales, costales y cinturas escapulares.
Impresión: Aparición de adenopatías periesofágicas y retrocrurales. Lesiones escleróticas óseas compatibles con metástasis.